DESCRIPCIÓN DE HALLAZGOS: Árbol traqueo-bronquial principal permeable. No se identifica imágenes de condensación ni nódulos sospechosos. Banda atelectásica en el lóbulo medio. Superficies pleurales y pericardio sin alteraciones. Grandes vasos mediastínicos de trayecto calibre conservado. Tronco arteria pulmonar mide 23 mm. Corazón de tamaño normal. No se identifican linfonodos mediastínicos aumentado de tamaño. Esqueleto óseo torácico sin lesiones de aspecto agresivo. Lesión de estirpe lipomatosa en la región escapular izquierda de 41 x 13 x 59 mm, ubicada por sobre el plano muscular y bajo la fascia, de márgenes bien delimitados. No se visualiza el lóbulo tiroideo izquierdo.
IMPRESIÓN: Nódulo de estirpe lipomatosa subfascial escapular izquierdo.